Tomografía computada de tórax

Hallazgos:
Vía aérea principal permeable. Atelectasia parcial del lóbulo inferior derecho. No se observa condensaciones ni nódulos sospechosos. Mínimo derrame pleural derecho. Grandes vasos mediastínicos de calibre normal, calcificaciones parietales de la aorta. Corazón de tamaño normal, calcificaciones coronarias. Líquido pericárdico laminar. No se observa adenopatías. Sin lesiones óseas de carácter agresivo.

Impresión diagnóstica:
Mínimo derrame pleural derecho. Ateromatosis aortocoronaria.